Tomografía computada de tórax
Descripción de hallazgos: Examen técnicamente adecuado, con buena opacificación de la arteria pulmonar y sus ramas. No se observan defectos de llene endovasculares en el árbol arterial pulmonar compatibles con trombos. Tronco de la arteria pulmonar de 28 mm de diámetro. Relación VD/VI < 1. Ambos valores en rango normal. Corazón aumentado de tamaño, con crecimiento del ventrículo izquierdo. Leve derrame pericárdico. Linfonodos paratraqueales bilaterales, subcarinales y paraesofagicos de hasta 12 mm. Árbol traqueo-bronquial principal permeable. Derrame pleural bilateral, mayora a derecha, donde se asocia a atelectasia - condensación del LII. No se observan nódulos pulmonares mayores de 4 mm. Tiroides de aspecto heterogéneo con nódulo calcificado derecho de 9 mm. Esqueleto torácico sin lesiones óseas destructivas.
Impresión diagnóstica: Examen negativo para tromboembolismo pulmonar. Derrame pleural bilateral, mayor a derecha, con atelectasia - condensación del LII. Cardiomegalia y leve derrame pericardico.